Informe de TC de tórax
Hallazgos: Tráquea y vía aérea central izquierda permeables. Opacidades de relleno alveolar en el lóbulo inferior y en vidrio esmerilado periféricas en el lóbulo superior a izquierda. No se visualiza el pulmón derecho. El espacio pleural derecho se encuentra ocupado por moderada a severa cantidad de líquido y gas, con algunas imágenes irregulares periféricas espontáneamente hiperdensas en el espesor del líquido hacia la base, de aspecto hemático. Desplazamiento de las estructuras de la línea media hacia la izquierda. Derrame pleural laminar izquierdo. Grandes vasos mediastínicos de calibre conservado. Corazón de tamaño normal. Calcificaciones en arterias coronarias, aorta y troncos supraaórticos. Leve neumomediastino. Linfonodos mediastínicos de tamaño conservado. Pequeña hernia hiatal por deslizamiento. Clips quirúrgicos en la región hiliar y basal derechas. Enfisema de las partes blandas de la pared torácica póstero-lateral derecha. Mínimo neumoperitoneo. Catéter venoso en vena cavs superior.
Impresión: Neumonectomía derecha. Moderado a severo hidroneumotórax derecho. Derrame pleural de aspecto hemático. Mínimo neumomediastino, neumoperitoneo y enfisema de las partes blandas de la pared torácica derecha. Opacidades en vidrio esmerilado y de relleno alveolar pulmonares izquierdas Derrame pleural laminar izquierdo. Ateromatosis cálcica aórtica, de troncos supraaórticos y de arterias coronarias.